TC de tórax
Hallazgos: La aorta torácica se ve adecuadamente representada, es de calibre normal, no presentando evidencia de disección, hematoma mural ni engrosamiento parietal. Cabe también destacar que ya no es visible derrame pericárdico, solo mínimo engrosamiento de aproximadamente 1,5 mm. El arco aórtico de calibre normal, troncos supraaórticos de calibre conservado, sin áreas de engrosamiento parietal, ni estenosis. Ramas abdominales de la aorta abdominal permeables y sin ares de estenosis ni dilatación, tampoco engrosamiento parietal. Arteria pulmonar de calibre normal al igual que sus ramas intrapulmonares. Corazón de tamaño normal. No hay linfonodos mediastínicos mayores de 10 mm., linfonodo paratraqueal inferior derecho previamente descrito mide 6 mm. Tráquea y bronquios principales permeables. Parénquima pulmonar sin nódulos, áreas de condensación, ni signos de enfermedad intersticial, fina banda atelectásica lingular y en lóbulo inferior izquierdo.
Impresión: Examen sin alteraciones de la aorta ascendente que sugieran vasculitis, la imagen descrita previamente de posible engrosamiento debe haber correspondido solo a derrame pericárdico. Resto sin alteraciones significativas.